TC de tórax

Descripción de hallazgos:
Árbol tráqueo bronquial principal permeable. No observo focos de condensación ni nódulos sospechosos. No observo derrame pleural. Corazón de tamaño normal. No observo derrame pericárdico. Grandes vasos mediastínicos de calibre y trayecto normales. No se observan linfonodos mediastínicos aumentados de tamaño. Esqueleto torácico sin lesiones traumáticas ni infiltrativas evidentes.

Impresión:
Examen sin evidencias de diseminación torácica.